Informe de TC de tórax
Hallazgos: Árbol tráqueo-bronquial principal permeable. Grandes vasos mediastínicos de trayecto y calibre normal. Pulmones adecuadamente insuflados, sin imágenes de condensación. Como variante anatómica se observa lóbulo de la ácigos. Numerosos nódulos pulmonares distribuidos al azar. de distintos tamaños que ha disminuido de tamaño. Se comparan los nódulos ubicados en los siguientes segmentos (medida anterior en paréntesis): Anterior LSI: 8 mm (10 mm). Superior LII: 5 mm (7 mm) Posterior del LID: 6 (8 mm) No se observa linfonodos mediastínicos aumentados de tamaño. No se observa derrame pleural ni neumotórax. Corazón de tamaño normal. No se observa derrame pericárdico.
Impresión: Nódulos pulmonares bilaterales de menor tamaño respecto a examen previo.